Descripción de hallazgos: Árbol traqueo-bronquial principal permeable. Condensación de gran parte del lóbulo superior izquierdo, del segmento superior del lóbulo inferior izquierdo y focos de condensación en los segmentos basales izquierdos, en el lóbulo superior, medio e inferior derechos. Leve derrame pleural izquierdo sin signos de loculación. Pericardio sin alteraciones. Corazón de tamaño normal. Linfonodos para-aórticos e hiliares izquierdo aumentados de tamaño de hasta 11mm. Grandes vasos mediastínicos de trayecto y calibre normales. Esqueleto torácico sin lesiones traumáticas ni infiltrativas evidentes.
Impresión diagnóstica: Condensación de gran parte del lóbulo superior izquierdo, del segmento superior del lóbulo inferior izquierdo y focos de condensación bilaterales compatible con compromiso infeccioso. Leve derrame pleural izquierdo sin signos de loculación.